Tomografía computada de tórax
Hallazgos: Tráquea y bronquios principales permeables, con algunas secreciones mucosas. Tubo traqueal bien posicionado. Atelectasia parcial de los lóbulos inferiores, de menor cuantía que en estudio previo. No se observa nódulos sospechosos ni focos de condensación. Corazón de tamaño normal. No se observa derrame pericárdico. Grandes vasos mediastínicos de calibre conservado. Adenopatías cervicales inferiores izquierdas, prevascular de 10 mm y paracardíacas de hasta 12 mm. Cambios degenerativos de la columna dorsal. No se observa lesiones óseas infiltrativas ni destructivas. Catéteres centrales bilaterales con extremo distal en vena cava superior. Sonda enteral con extremo distal avanzado a abdomen. Nódulo calcificado tiroideo izquierdo.
Impresión diagnóstica: Atelectasia parcial de los lóbulos inferiores, de menor cuantía. Leve derrame pleural bilateral. Resto sin cambios.